Descripción de hallazgos: Examen técnicamente adecuado, con buena opacificación de la arteria pulmonar y sus ramas. Defectos de llene parciales rodeados de contraste en ramas pulmonares segmentarias para el lóbulo inferior izquierdo. El tronco de la arteria pulmonar mide 32 mm de diámetro. Cámaras cardíacas de tamaño conservado, con relación VD/VI <1 . Pericardio sin alteraciones. Arbol traqueobronquial principal permeable. No se observan imágenes de condensación ni nódulos pulmonares sospechosos. Finas bandas atelectásicas subsegmentarias bibasales. No se observan adenopatías mediastínicas o hiliares. Cambios degenerativos de la columna dorsal, sin lesiones de aspecto agresivo. Nódulo tiroideo derecho hipodenso de 20 mm.
Impresión: Tromboembolismo pulmonar agudo de ramas segmentarias, sin signos de sobrecarga ventricular derecha. Signos de hipertensión pulmonar. Bandas atelectásicas subsegmentarias bibasales. Nódulo tiroideo derecho, se sugiere estudio ecográfico dirigido.